HALLAZGOS: Árbol traqueo-bronquial principal permeable. No se observan imágenes de condensación. Trazas de enfisema centroacinar y leve paraseptal de predominio en lóbulos superiores, con bullas a derecha de hasta 29 mm de diámetro. Nódulos sólidos de 8 mm y uno subpleural de 4 mm (imágenes 127 y 243) en el segmento basal posterior del lóbulo inferior izquierdo. Pequeño nódulo de 3 mm en segmento basal posterior de lóbulo inferior derecho (imagen 253) y otro de morfología poligonal en el segmento basal lateral de 6 mm (imagen 241). Superficies pleurales y pericardio sin alteraciones. Corazón tamaño normal. Calcificaciones en vasos coronarios. Grandes vasos mediastínicos de calibre y trayecto conservado. Adenopatía subaórtica de 10 mm el eje corto. Múltiples linfonodos prominentes y de morfología redondeada, con una adenopatía axilar izquierda de hasta 15 mm. Adenopatías retropectorales bilaterales, mayores a izquierda, donde miden hasta 13 mm. En esqueleto torácico se identifican pequeñas lesiones líticas de hasta 7mm en cuerpos vertebrales de T1, T2 y T3 y en elementos posteriores de T1, difíciles de caracterizar por su pequeño tamaño.
IMPRESIÓN: Nódulos pulmonares de naturaleza indeterminada. Leve enfisema pulmonar. Adenopatía subaórtica, adenopatías axilares y retropectorales bilaterales, indeterminadas. Ateromatosis de vasos coronarios. Pequeñas lesiones líticas en cuerpos vertebrales de vértebras torácicas altas, no caracterizadas por su pequeño tamaño.